Tomografía computada de tórax
Hallazgos: Tráquea y bronquios principales permeables. Pulmones de volumen normal, leve incremento de la densidad mal delimitado en vidrio esmerilado del lóbulo inferior derecho, mínimo enfisema en ambos lóbulos superiores. Nódulo pulmonar de 5 mm en lóbulo superior derecho (imagen 38). No observo adenopatías mediastínicas. Calcificaciones aórticas y coronarias escasas.
Impresión diagnóstica: Leve opacidad en vidrio esmerilado del lóbulo inferior derecho, probablemente inflamatoria infecciosa. Nódulo pulmonar indeterminado. Ateroma aórtico y coronario.